Informe de TC de tórax

Hallazgos:
Tráquea y bronquios fuentes permeables, de calibre normal. Persisten sin cambios los nódulos en el lóbulo superior derecho segmento anterior (47) e izquierdo en língula (181). Sin condensación, derrame pleural ni neumotórax. No se observa linfonodos mediastínicos mayores de 10 mm. Corazón de tamaño normal. Sin derrame pericárdico. Tronco de la arteria pulmonar de calibre normal, mide 28 mm- Aorta de trayecto y calibre normal. Ateromatosis aórtica. Esqueleto torácico sin lesiones infiltrativas ni traumáticas evidentes. Secuelas de fractura costales bilaterales. Reservorio de quimioterapia en región pectoral derecha, con extremo distal en unión cavoatrial.

Impresión:
Estudio sin evidencia de diseminación intratorácica. Ateromatosis aórtica.